TC de tórax
Hallazgos: Vía aérea principal permeable. No se observan focos de condensación. Nódulo subpleural de 4 mm en el segmento basal lateral del LII, sin cambios respecto a examen previo. Placas pleurales calcificadas en región diafragmática y parietal bilateral, sin compromiso de pleura mediastinica, nodularidad ni placas concéntricas. No se observa derrame pleural. No se observa linfonodos mediastínicos aumentados de tamaño. Corazón de tamaño normal. Grandes vasos mediastínicos de trayecto y calibre normal. Cambios degenerativos de columna dorsal.
Impresión: Control de enfermedad pleural por asbestos, sin signos de progresión ni agresividad. Nódulo basal izquierdo sin cambios en más de 2 años, criterio de benignidad.